Informe de TC de tórax
Hallazgos: Árbol tráqueo-bronquial principal permeable. Grandes vasos mediastínicos de trayecto y calibre normal. No se identifican imágenes de condensación ni nódulos pulmonares sospechosos. Mínimo engrosamiento de bronquios segmentarios en los lóbulos superiores. No se observa derrame pleural ni pericárdico No se observan adenopatías mediastínicas Corazón de tamaño normal.
Impresión: Leves cambios inflamatorios de la vía aérea.